Tomografía computada de tórax
Hallazgos: Vía aérea principal permeable. Atelectasia subtotal del lóbulo inferior derecho, predominantemente en los segmentos basales. Atelectasias segmentarias en el LM, lingular inferior y en el LII. Quiste de 12 mm en el segmento lateral del lóbulo medio. No se observa derrame pleural. Cámaras cardíacas de tamaño conservado. Leve derrame pericárdico. Ateromatosis de vasos coronarios. Grandes vasos mediastínicos de calibre normal. Ateromatosis aórtica y de vasos supraaórticos. No se observan linfonodos mediastínicos ni axilares aumentados de tamaño No se identifican lesiones óseas destructivas. Fractura por aplastamiento y esclerosis de los cuerpos vertebrales T12, L2 y L3. Secuelas de fracturas costales anteriores izquierdas. Pequeña hernia hiatal por deslizamiento. Pequeña calcificación de las partes blandas de la región supraclavicular derecha.
Impresión: Atelectasia subtotal del LID y atelectasias subsegmentarias en el LM, LSI y LII. Leve derrame pericárdico. Ateromatosis aortocoronaria y de vasos supraaórticos. Fracturas por aplastamiento de los cuerpos vertebrales T12, L2 y L3.